Informe de TC de tórax

Hallazgos:
Árbol traqueo-bronquial principal permeable. No se identifican imágenes de condensación. Opacidad nodular subpleural de 7 mm asociada a imagen quística aérea en la región apical del lóbulo superior derecho (imagen 83 sería 5). Tenues opacidades reticulares en el aspecto posterior de ambos lóbulos inferiores, mayor a derecha, que disminuyen parcialmente con adquisición en prono, inespecíficas. Mínimo líquido pericárdico. Superficies pleurales sin alteraciones. Aumento de tamaño del VI. Grandes vasos mediastínicos de calibre y trayecto conservados. Aorta torácica de 39 mm. Corazón de tamaño normal. Tenues calcificaciones en vasos coronarios. Pequeño nódulo hipodenso tiroideo derecho de 6 mm. Pequeña adenopatía hiliar derecha de 11 mm. Restantes linfonodos mediastínicos menores de 10 mm. Esqueleto torácico sin lesiones destructivas o infiltrativas evidentes. Cambios degenerativos en columna dorsal.

Impresión:
Opacidad nodular apical derecha asociada a imagen quística, de naturaleza indeterminada. Mínimo derrame pericárdico. Signos de crecimiento ventricular izquierdo. Pequeña adenopatía hiliar derecha, inespecífica. Ateromatosis de vasos coronarios. Nódulo tiroideo derecho.